Tomografía computada de tórax

Descripción de hallazgos:
Árbol traqueo-bronquial principal permeable. Tapón de mucus en un bronquio subsegmentario para el segmento medial del lóbulo medio y de bronquios subsegmentarios de la língula, asociado a atelectasia subsegementarias en los segmentos previamente descritos. No se observan imágenes de condensación. Nódulo sólido de 4 mm en el segmento basal posterior del lóbulo inferior derecho, de naturaleza indeterminada. Superficies pleurales y pericardio sin alteraciones. Corazón de tamaño normal. Grandes vasos mediastínicos de calibre normales. Ateromatosis cálcica aórtica y de vasos supraaórticos. Gran bocio tiroideo, mide hasta 55 mm en su diámetro anteroposterior, extendiéndose al mediastino superior y desplazando los grandes vasos mediastínicos a este nivel y disminuye el lumen traqueal aproximadamente en un 30%. No se observan linfonodos mediastínicos aumentados de tamaño. Esqueleto torácico sin lesiones traumáticas. Focos de enostosis en T3 y T5, sin significado patológico.

Impresión diagnóstica:
Atelectasias subsegmentarias de lóbulo medio y língula. Nódulo sólido del lóbulo inferior derecho de naturaleza indeterminada. Ateromatosis aórtica y de vasos supraaórticos. Bocio tiroídeo con extensión intratoráxica.